Informe de TC de tórax

Antecedentes:
Tumor supraglotis T2 en el seno límites.

Descripción de hallazgos:
Tráquea y bronquios principales permeables. Estructuras vasculares mediastínicas de trayecto y calibre normales. No se observa linfonodos mediastínicos aumentados de tamaño. Escasas placas calcificadas en las paredes del arco aórtico. Cámaras cardíacas de tamaño normal. Pericardio fino. No se identifican nódulos pulmonares sospechosos.

Impresión:
Sin evidencia de diseminación intratorácica.